Tomografía computada de tórax
Hallazgos: Densidades reticulares inter lobulillares e imágenes de panal en ambos campos pulmonares de distribución preferentemente periférica y basal. No se observa áreas de atenuación en vidrio esmerilado. No se observa nódulo centro lobulillares. El árbol tráqueo bronquial principal se observa permeable. El tronco de la arteria pulmonar se observa dilatado. Mide aproximadamente 3,5 cm. Calcificaciones en arterias coronales y en aorta. Cámaras cardiacas de tamaño dentro de los rangos normales. Importante distensión del esófago. Aumento de tamaño de la glándula tiroides, con algunas imágenes nodulares hipondensas y calcificaciones en su espesor. Su lobulo izquierdo e istmo se insinúan en mediastino anterior.
Impresión: Enfermedad pulmonar difusa con elementos de fibrosis y un patrón compatible con UIP. Bocio intratorácico. Ateromatosis cálcica aórtica y coronaria.